TC de tórax
Hallazgos: Artefacto por movimiento respiratorio, que disminuye la calidad de imagen. Sonda enteral avanzada a abdomen. Tráquea y bronquios principales permeables, leve engrosamiento parietal bronquial de los lóbulos inferiores. Atelectasias bibasales. Sin condensación, nódulos ni neumotórax. Tampoco derrame pleural. No se observa linfonodos mediastínicos mayores de 10 mm. Linfonodos hiliares izquierdos calcificados. Corazón de tamaño normal. Sin derrame pericárdico. Grandes vasos mediastínicos de trayecto y calibre normal. Placas de ateroma, algunas calcificadas en arco aórtico y aorta descendente. Esqueleto torácico sin lesiones infiltrativas ni traumáticas evidentes. Discopatía degenerativa de columna vertebral.
Impresión: Ateromatosis aórtica.